TC de tórax

Hallazgos:
Árbol traqueo-bronquial principal permeable. Opacidades en banda y en vidrio esmerilado en segmentos basales posterior y lateral del lóbulo inferior izquierdo, ya presentes en menor cuantía en estudio previo y que disminuyen parcialmente con el decúbito. Asocia desviación a izquierda de estructuras mediastínicas. Persisten las atelectasias subsegmentarias en los lóbulos inferiores y en língula. No se identifican nódulos pulmonares sospechosos. Pequeños nódulos calcificados derechos, benignos. No se observa derrame pleural significativo. Leve derrame pericárdico, de localización posterior. Corazón aumentado de tamaño. Calcificaciones en vasos coronarios. Grandes vasos mediastínicos de trayecto y calibre normales. Placas calcificadas en raíz aórtica, arco aórtico, aorta descendente y troncos supraaórticos. No se observa linfonodos mediastínicos, hiliares ni axilares aumentados de tamaño. Nódulo hipodenso tiroideo derecho de 10 mm, sin variación. Esqueleto torácico sin lesiones traumáticas ni destructivas evidentes.

Impresión:
Opacidades basales izquierdas, asociado a disminución de volumen del lóbulo inferior izquierdo, de aspecto atelectásico. Parece menos probable origen inflamatorio- infeccioso. Cardiomegalia. Leve derrame pericárdico. Ateromatosis cálcica aortocoronaria y de vasos supraaórticos. Pequeño nódulo tiroideo derecho.